TOMOGRAFÍA COMPUTADA DE TÓRAX
DESCRIPCIÓN DE HALLAZGOS: Troncos supraaórticos permeables, sin alteraciones de su pared. Aorta ascendente de calibre normal, mide hasta 26 mm, sin engrosamiento parietal. Arco aórtico de calibre conservado, mide 20 mm, sin áreas de engrosamiento parietal. Engrosamiento parietal difuso de la aorta, que se extiende desde el istmo hasta la aorta descendente abdominal, por sobre la emergencia de las arterias renales, realza con el medio de contraste y mide hasta 5 mm de espesor. No se identifica cambios inflamatorios significativos del tejido adiposo periaórtico. Leve dilatación del tercio medio de la aorta descendente hasta 31 mm, descrita en el estudio previo, que no ha variado de tamaño. En relación a esta última se observa un discreto engrosamiento parietal hipodenso, irregular y focal asociado a pequeñas calcificaciones parietales. El diámetro mínimo de la aorta es de 10 mm, a la altura de la emergencia de la arteria mesentérica superior. Arteria pulmonar de grosor parietal normal. No se identifica defectos de llene sugerentes de trombos. El tronco pulmonar mide 24 mm. Corazón de tamaño normal. Árbol traqueo-bronquial principal permeable. Pulmones sin imágenes de condensación ni nódulos sospechosos. Superficies pleurales y pericardio sin alteraciones. Linfonodos mediastínicos de tamaño conservado. Orígenes de tronco celíaco, arteria mesentérica superior, arterias renales y arteria mesentérica inferior permeables. Discreta dilatación del origen de la arteria renal izquierda.
IMPRESIÓN DIAGNÓSTICA: Control de enfermedad de Takayasu, sin cambios significativos en su extensión ni en los calibres de la aorta descendente. Leve mayor irregularidad de la superficie luminal de la aorta descendente torácica.